TC de tórax

Hallazgos:
Árbol traqueo-bronquial principal permeable. Pulmones adecuadamente insuflados, con presencia de imágenes lineales irregulares y tenue vidrio esmerilado en ambos lóbulos inferiores de distribución periférica y hacia zonas de declive, los cuales se modifican, pero no desaparecen completamente en las adquisiones en prono. No se identifican bronquiectasias por tracción ni bronquiolectasias asociadas en estas zonas. Pequeño nódulo de 1,5 mm en segmento lingular superior, inespecífico (S2 93/175). Tenue opacidad mal definida en língula (S2 85/175), inespecífica. No se observan imágenes de condensación ni otros nódulos en el parénquima pulmonar. Superficies pleurales y pericardio sin alteraciones. Corazón de tamaño normal. Grandes vasos mediastínicos de trayecto y calibre normales. No se observan linfonodos mediastínicos aumentados de tamaño. Esqueleto torácico sin lesiones.

Impresión:
Los hallazgos descritos en ambos lóbulos inferiores impresionan ser por fenómenos hipoventilatorios. Tenue opacidad en lingula, inespecífica, que se sugiere controlar.